Informe de TC de tórax
Hallazgos: Árbol bronquial principal, lobar y segmentario permeable. En el tercio medio de la pared posterior de la tráquea se observa un tumor sólido polipoideo, lobulado, con densidad de partes blandas, de 13 x 13 x 20 mm. de eje mayor, que ocluye aproximadamente el 75% del lumen y que realza en fase con contraste. El plano inferior de la lesión se ubica a 20 mm de la carina. No se observa invasión de estructuras mediastínicas adyacentes, sin embargo la lesión se encuentra adosado a la pared posterior de la traquea, la cual se observa engrosada en la región superior y podría estar infiltrada. Grandes vasos mediastínicos de trayecto y calibre normal. Pulmones bien insuflados, sin imágenes de condensación. Tenues opacidades bibasales en vidrio esmerilado. Nódulo de 3,8 mm en lóbulo medio y otro de 3,4 mm en lóbulo superior derecho de aspecto indeterminado. No se observa derrame pleural. No se observa linfonodos mediastínicos aumentados de tamaño. Corazón de tamaño normal. Nódulos tiroideos izquierdos.
Impresión: Tumor sólido en el tercio medio de la pared posterior traqueal, que ocluye aproximadamente el 75% del lumen. Sin evidencia de invasión a estructuras vecinas. Nódulos pulmonares menores de 4 mm. de aspecto indeterminado.